Tomografía computada de tórax

Antecedentes clínicos:
Aneurisma de aorta ascendente.

Hallazgos:
Dilatación de la aorta ascendente con compromiso de la raíz aórtica, sin signos de complicación. La medidas de la aorta son las siguientes: Anillo valvular: 32 mm. Región sinusal: 50 mm. Región tubular de aorta ascendente: 47 mm. Aorta ascendente distal: 38 mm. Cayado aórtico. 39 mm. Aorta descendente proximal: 35 mm. Aorta descendente distal: 31 mm. Troncos supraaórticos permeables y calibre conservado Tronco de la arteria pulmonar de calibre conservado, mide 29,6 mm. La rama derecha mide 34 mm y la izquierda 31 mm, afinándose hacia distal. Corazón de tamaño normal. No se observan adenopatías hiliares o mediastínicas. Tráquea y bronquios permeables. Parénquima pulmonar sin focos de condensación o nódulos sospechosos. No se observa derrame pleural.

Impresión diagnóstica:
Aneurisma de aorta ascendente con compromiso de la raíz aórtica.